Hallazgos:
Vía venosa central subclavia izquierda con su extremo distal en vena cava superior. Ingresando por 5° espacio intercostal izquierdo se observa tubo de drenaje dirigido hacia base pulmonar. Adecuada insuflación pulmonar. No se evidencia neumotórax. El árbol traqueobronquial principal se observa permeable. En relación a ambas bases pulmonares se identifica derrame pleural que impresiona estar de menor cuantía que en examen previo del día 10 de abril. Junto a este derrame se observan fenómenos atelectásicos pasivos bibasales. No observo nódulos pulmonares. Aorta torácica y vasos supraaórticos de trayecto y calibre conservados, permeables. Se observa un defecto de llene que ocupa parcialmente el lumen de la arteria interlobar derecha y se insinúa a la rama segmentaria superior que impresiona estar de menor tamaño que en examen previo. Cámaras cardíacas de tamaño normal. Se observan algunas adenopatías en relación al espacio retrotraqueal y pericárdico anterior.

Impresión diagnóstica:
Tromboembolismo pulmonar derecho que impresiona estar de menor tamaño que en comparación a estudio previo. Pequeño derrame pleural bilateral, asociado a fenómenos atelectásicos pasivos, que también impresionan estar de menor tamaño que en estudio previo. Tubo de drenaje pleural bien situado.